Informe de TC de tórax
Descripción de hallazgos: Vía aérea principal permeable. No se observan focos de condensación ni nódulos pulmonares sospechosos. Densidades irregulares en segmento apical de LSD asociadas a algunas calcificaciones gruesas, de aspecto residual. No se observa derrame pleural. Grandes vasos mediastínicos nódulo de calibre conservado. Finas calcificaciones parietales de la aorta descendente. Corazón de tamaño normal. Calcificaciones coronarias. Linfonodos mediastínicos de tamaño normal. Esqueleto torácico sin lesiones destructivas.
Impresión: Cambios de aspecto cicatricial pulmonares apicales derechos. Leve ateromatosis aortocoronaria.